Hallazgos:
Aorta torácica de calibre normal, sin evidencia de hematoma parietal ni disección. Tampoco observo placas ulceradas. Finas placas ateromatosas calcificadas en la cara inferior del arco aórtico, sin evidencia de complicación. Tronco supraaórticos presentan origen conjunto del tronco arterial braquiocefálico y carótida izquierda, no presentan estenosis ni placas significativas. Calcificaciones ateromatosas en arteria coronaria descendente anterior y circunfleja. Corazón de tamaño conservado, no observo trombo en la orejuela. Arteria pulmonar de calibre normal, observando un pequeño defecto periférico no obstructivo en la rama interlobar izquierda. Traquea y bronquios principales permeables, pulmones insuflados, sin imágenes de condensación. Finas atelectasias subsegmentarias en ambos lóbulos inferiores.

Impresión:
Pequeño defecto de arteria pulmonar izquierda, probablemente secuelar de episodio de tromboembolismo pulmonar. No observo alteraciones significativas de la aorta torácica, solo discreta ateromatosis de arco. Ateromatosis coronaria.